Tomografía computada de tórax

Hallazgos:
Aorta torácica, y también significativa de las arterias coronarias. Los diámetros aproximados de la raíz aórtica: - Plano valvular 23 mm. - Senos de Valsalva 30 mm. - Unión sinotubular 24 mm. - Aorta ascendente 34 mm. - Arco aórtico 23 mm. - Aorta descendente 25 mm. No se observa calcificación significativa de la aorta ascendente ni el arco. Aorta ascendente moderadamente tortuosa, sin calcificación. Arteria pulmonar de calibre normal. Corazón de tamaño normal. No hay alteraciones pericárdicas. Cabe consignar que no se observa apoyo de estructuras vasculares mayores mediastínicas ni corazón en la región retroesternal. Esófago torácico de características normales, pequeña hernia hiatal de contenido adiposo. Arbol traqueo bronquial principal permeable. No observo signos de enfermedad intersticial. Nódulo de 4 mm en el plano de la cisura mayor izquierda. Dos pequeños nódulos de 3 y 6 mm en el LSI (segmento anterior y língula) Atelectasia plana en base derecha. No hay derrame pleural ni pericárdico. Fracturas costales consolidadas a izquierda. Fractura flexo compresiva del cuerpo vertebral D12 con acuñamiento anterior de este.

Impresión diagnóstica:
Esclerosis severa de la válvula aórtica. Fracturas costales y fractura flexo compresiva vertebral. Nódulo no calcificado de forma triangular en el plano cisural izquierdo. Nódulo de aspecto indeterminado en el campo pulmonar izquierdo.